DESCRIPCIÓN DE HALLAZGOS:
Árbol traqueo bronquial principal permeable. Signos de enfermedad pulmonar difusa con fibrosis, caracterizada por extensas aéreas de panalización, bronquiectasias por tracción y retículo, de marcado predominio basal y periférico. Enfisema paraseptal y centrolobulillar bilateral. No se observan focos de condensación ni nódulos sospechosos. Superficies pleurales y pericardio sin alteraciones. Corazón de tamaño normal. Pequeñas calcificaciones aisladas en territorio de arteria coronarias. Grandes vasos mediastínicos de trayecto y calibre normal. Linfonodo paratraqueal inferior derecho de 10 mm, inespecífico. Esqueleto óseo sin lesiones de aspecto agresivo.

IMPRESIÓN:
Enfermedad pulmonar difusa con patrón consistente con UIP. Enfisema paraseptal y centrolobulillar bilateral.